Hallazgos:
Árbol traqueo-bronquial principal permeable, con leve engrosamiento de las paredes bronquiales. No se observan imágenes de condensación, nódulos pulmonares sospechosos ni derrame pleural. Bandas atelectásicas basales derechas. Engrosamiento parietal concéntrico masiforme del esófago en su tercio medio y distal, de aproximadamente 45 mm de longitud craneocaudal, que determina obliteración del lumen. Se logran identificar planos de clivaje adiposo tanto en su relación con la aorta descendente, como con la aurícula izquierda. No se observa compresión del bronquio fuente izquierdo. Corazón de tamaño normal. No se observa derrame pericárdico. Grandes vasos mediastínicos de trayecto y calibre normales. No se observan linfonodos mediastínicos aumentados de tamaño. Cambios degenerativos de la columna dorsal.

Impresión diagnóstica:
Engrosamiento parietal masiforme del esófago medio y distal que puede tener un origen neoplásico. Debe ser estudiado con endoscopia digestiva alta. Bandas atelectásicas basales derechas.